TC DE TÓRAX
ANTECEDENTES: CA testicular operado 2017.
HALLAZGOS: Tráquea y bronquios principales permeables. Estructuras vasculares mediastínicas de trayecto y calibre normales. No se observa linfonodos mediastínicos aumentados de tamaño. Corazón de tamaño normal. Pericardio fino. Pequeños nódulos pulmonares bilaterales estables en tamaño. Superficie pleural lisa.
IMPRESIÓN: Control CA testicular sin evidencia de diseminación intratorácica.